TC de tórax
Hallazgos: Árbol traqueobronquial permeable. Pequeño traqueocele posterolateral derecho. Condensación focal paracisural en el segmento posterior del lóbulo superior derecho. Presenta una pequeña imagen aérea en su espesor que puede corresponder a cavitación o bronquiectasia. En el parénquima pulmonar adyacente se observa escasas densidades centrolobulillares, algunas con configuración en árbol en brote. Escasas formaciones quísticas de paredes finas en ambos pulmones, las mayores de hasta 13 mm de diámetro. Escasos septos interlobulillares engrosados en el lóbulo medio. Grandes vasos mediastínicos sin alteraciones, salvo algunas placas ateromatosas calcificadas en las paredes aorticas. Cámaras cardiacas de tamaño y configuración normal. Linfonodos de tamaño normal. Lipoma intramuscular subescapular izquierdo. .